Tomografía computada de tórax
Hallazgos: Árbol traqueo-bronquial principal permeable. Cánula de traqueostomía con extremo distal a 38 mm de la carina, bien posicionada. Similar extensión del compromiso pulmonar bilateral, con leve menor densidad de los focos de condensación de los lóbulos superiores, particularmente a derecha y en el lóbulo medio. No se observa neumotórax. Líquido pleural laminar bilateral. Corazón de tamaño normal. Superficie pericárdica sin alteraciones. El tronco de la arteria pulmonar mide 37 mm. El resto de los grandes vasos mediastínicos de trayecto y calibre normal. Catéter venoso de inserción periférica derecho con extremo distal en tronco braquiocefálico derecho. Catéter venoso central yugular derecho con extremo distal en vena cava superior. No se observa linfonodos mediastínicos aumentados de tamaño. Esqueleto torácico sin lesiones de aspecto agresivo. Esteatosis hepática difusa. Esplenomegalia. Sonda enteral con extremo distal en el antro gástrico. Signos de edema de las partes blandas de la pared abdominal superior.
Impresión diagnóstica: Leve menor compromiso pulmonar en los lóbulos superiores. El resto de las opacidades son de similar extensión y densidad. El resto sin cambios significativos.